INFORME DE TC DE TÓRAX

HALLAZGOS:
Examen técnicamente adecuado, con buena opacificación de la arteria pulmonar y sus ramas. Se observa leve tortuosidad algunas ramas distales en ambas bases pulmonares. No se observan defectos de llene en el árbol arterial pulmonar compatibles con trombos. Tronco de la arteria pulmonar de 30 mm de diámetro. Cámaras cardiacas de tamaño conservado, con relación VD/VI < 1. Derrame pericárdico. Grandes vasos mediastínicos sin alteraciones. Leve derrame pleural izquierdo. Bronquiectasias en lóbulo superior izquierdo. Impactaciones mucosas en ambos lóbulos pulmonares superiores. Condensación, - atelectasia basal izquierda. Atelectasias parciales en língula, lóbulo medio y lóbulo inferior derecho. Adenopatías hiliares izquierdas de hasta 9 mm. Esqueleto torácico sin lesiones traumáticas ni infiltrativas evidentes. Base límite superior alto.

IMPRESIÓN DIAGNÓSTICA:
Examen sin evidencias de tromboembolismo pulmonar. Condensación - Atelectasia basal izquierda. Atelectasias parciales bilaterales. Bronquiectasias a izquierda e impactaciones mucosas bilaterales. Leve derrame pleural izquierdo. Adenopatías hiliares izquierdas. Dilatación del tronco de la arteria pulmonar. Derrame pericárdico.